Informe de TC de tórax
Hallazgos: Insuflación pulmonar adecuada. Árbol tráqueo bronquial principal permeable. Estructuras vasculares mediastínicas de trayecto y calibre normal. Abundantes placas ateromatosas calcificadas en las paredes aórticas. No se observan linfonodos mediastínicos aumentados de tamaño. Cámaras cardíacas de tamaño normal. Pequeñas calcificaciones pleurales en la base izquierda, asociada a finos tractos lineales en el parénquima pulmonar. Nodulo pulmonar calcificado de 3 mm en el segmento apicoposterior del lobulo superior izquierdo.
Impresión: Calcificación pleural de carácter inespecifico en la base izquierda. Nodulo pulmonar calcificado de aspecto benigno en el lobulo superior izquierdo.